DESCRIPCIÓN DE HALLAZGOS:
Vía aérea principal permeable. Se han resuelto las opacidades de vidrio esmerilado bilaterales descritas en estudio previo. No se identifica imágenes de condensación ni nódulos pulmonares de carácter sospechoso. Superficies pleurales y pericardio sin alteraciones. Corazón de tamaño normal. Grandes vasos mediastínicos de calibre y trayecto conservados. No se observa linfonodos aumentados de tamaño. Esqueleto torácico sin lesiones destructivas o infiltrativas evidentes. Reservorio de quimioterapia en región pectoral derecha con extremo distal del catéter insinuado en aurícula derecha.

IMPRESIÓN:
Sin evidencias de diseminación secundaria.